TOMOGRAFÍA COMPUTADA DE TÓRAX
HALLAZGOS: Examen técnicamente adecuado, con buena opacificación de la arteria pulmonar y sus ramas. Pequeño defecto de llene central de una rama subsegmentaria del segmento basal posterior derecho, compatible con un trombo. No se observan otros defectos de llene en el árbol arterial pulmonar. Tronco de la arteria pulmonar de 25 mm de diámetro. Cámaras cardiacas de tamaño conservado, con relación VD/VI < 1. Grandes vasos mediastínicos de calibre conservado. Moderada cantidad de placas calcificadas aórticas y algunas en vasos supraaórticos. Calcificaciones en vasos coronarios. No se observan linfonodos mediastínicos aumentados de tamaño. Superficies pleurales y pericardio sin alteraciones. Árbol traqueo-bronquial principal permeable. Escasas secreciones traqueobronquiales. Pulmones poco insuflados, sin imágenes de condensación ni nódulos mayores de 5 mm. Leve ascenso del hemidiafragma izquierdo, con bandas atelectásicas basales ipsilaterales. Esqueleto torácico sin lesiones infiltrativas evidentes. Aplastamiento de algunos cuerpos vertebrales lumbares altos. Esófago yeyuno anastomosis término-lateral ascendida al tórax.
IMPRESIÓN: Tromboembolismo pulmonar de una rama subsegmentaria basal posterior derecha, de aspecto reciente, sin signos de sobrecarga del VD. Ateromatosis aortocoronaria y de vasos supraaórticos.